Tomografía computada de tórax

Descripción de hallazgos:
Tráquea y bronquios principales permeables. Aorta y arteria pulmonar permeable, de calibre normal. Corazón de tamaño normal. Pulmones bien insuflados. Se observan al menos 12 nódulos en ambos pulmonares, no presentes en examen previo, el mayor de 9 mm en segmento superior de la língula. Atelectasias subsegmentarias bibasales. No se observa derrame pleural. Adenopatías en ventana aorto-pulmonar, pretraqueales superiores e inferiores subcarinales e hiliares derechas.

Impresión:
Nódulos pulmonares de reciente aparición, compatibles con implantes secundarios asociados a adenopatías hiliares y mediastínicas.